Informe de TC de tórax

Hallazgos:
Árbol traqueobronquial principal permeable. Persiste dilatación bronquial y bandas parenquimatosas en región apical izquierda. No se observan imágenes de condensación ni nódulos sospechosos. Grandes vasos mediastínicos de trayecto y calibre normal. Corazón de tamaño normal. Mínimas placas ateromatosas en el arco aórtico y coronarias. No se observan linfonodos aumentados de tamaño en el mediastino. No se observan lesiones óseas destructivas en el esqueleto torácico. Espondilosis dorsal. Osificación anómala en el vértice de la escápula derecha como variante anatómica.

Impresión diagnóstica:
Sin evidencia de diseminación neoplásica en el tórax.